Tomografía computada de tórax

Hallazgos:
Los pequeños nódulos pulmonares descritos en examen previo no presentarían variaciones. El mayor de ellos a derecha se ubica en el segmento lateral y mide 3 mm. de diámetro. Otro nódulo se observa en el lóbulo inferior izquierdo en el segmento posterior de 5 mm. de diámetro. En tomografía de junio de 2009 se visualizaba este nódulo y parece no presentan cambios significativos. Persiste un engrosamiento pleural nodular de la superficie pleural en el lóbulo inferior derecho de 20 mm. de diámetro, también sin variaciones. En el mediastino los grandes vasos presentan configuración y calibre conservado. No se observan linfonodos mediastínicos aumentados de tamaño. Adenopatías retrocrurales de hasta 2.5 cm., sin variaciones.

Impresión diagnóstica:
Tomografía computada de tórax sin variaciones significativas al comparar con estudios previos.